Informe de TC de tórax

Hallazgos:
El conjunto de alteraciones congénitas descritas en estudio anterior no presentan alteraciones. Leve enfisema pulmonar centrolobulillar. Pequeño granuloma calcificado en el lóbulo superior izquierdo. No se observan nódulos pulmonares en este control. Grandes vasos de calibre y trayecto normal. Linfonodos mediastínicos sin alteraciones.

Impresión diagnóstica:
Examen sin cambios al comparar con estudio anterior. No se observan nódulos pulmonares ni pleurales en este control.